TOMOGRAFÍA COMPUTADA DE TÓRAX
HALLAZGOS: Tronco de arteria pulmonar de calibre normal. Ramas principales permeables. En las ramas intrapulmonares no observo evidencia tromboembolismo. Tráquea y bronquios principales permeables. Engrosamiento de paredes bronquiales y tapones mucosos hacia lóbulos inferiores. Trazas de enfisema. No observo foco de condensación. Derrame pleural laminar, atelectasia pasiva parcial de lóbulos inferiores. No observo calcificación o engrosamiento pericárdico. Catéter de hemodiálisis derecho, con imagen hipodensa adosadas, posiblemente trombo no oclusivo. Ateromatosis cálcica de la aorta torácica.
IMPRESIÓN: Examen negativo para tromboembolismo pulmonar actual. Cambios inflamatorios de la vía aérea. Mínimo derrame pleural, atelectasia basal. Imagen de trombo adherido a catéter de hemodiálisis. Ateromatosis aórtica.